Informe de TC de tórax
Hallazgos: Examen técnicamente adecuado, con buena opacificación de la arteria pulmonar y sus ramas. No se observan defectos de llene en el árbol arterial pulmonar compatibles con trombos. Tronco de la arteria pulmonar de 21 mm de diámetro. Cámaras cardiacas de tamaño conservado, con relación VD/VI < 1. Grandes vasos mediastínicos de trayecto y calibre normales. Ateromatosis calcificada de aorta torácica. No se observan linfonodos mediastínicos mayores de 10 mm. Superficies pleurales y pericardio sin alteraciones. Árbol traqueo-bronquial principal permeable. Pulmones adecuadamente insuflados, sin imágenes de condensación ni nódulos sospechosos. Nódulo paracisural derecho, poligonal, de 6 mm, con aspecto de linfonodo. Signos de enfermedad pulmonar intersticial caracterizado por engrosamiento septal inter e intralobulillar, de distribución periférica, mayor hacia las bases, asociado a bronquiolectasias por tracción. No se observa panal. Nódulos centrolobulillares y patrón de árbol en brote en segmentos anteriores de ambos lóbulos superiores y lóbulo medio. Esqueleto torácico sin lesiones traumáticas ni infiltrativas evidentes.
Impresión diagnóstica: Examen sin evidencias de tromboembolismo pulmonar. Signos de enfermedad pulmonar intersticial, con elementos de fibrosis, patrón inconsistente con UIP. Signos de bronquiolitis infecciosa en lóbulos superiores y lóbulo medio. Ateromatosis aórtica.